Hallazgos: Se logra adecuado contraste a nivel de arteria pulmonar y ramas segmentarias. No se observan defectos de llene sugerentes de trombos. Arteria pulmonar a nivel de la bifurcación de calibre normal. Cámaras cardiacas de tamaño normal, sin desviación de septo y con relación VD/VI menor a 1. Grandes vasos mediastínicos de trayecto y calibre normal. Pulmones poco insuflados, con opacidades con broncograma aéreo y disminución de volumen de los segmentos basales de ambos lóbulos inferiores, y parcialmente del lóbulo medio y del segmento lingular del LSI. No se observa derrame pleural. No se observa linfonodos mediastínicos aumentados de tamaño. Corazón de tamaño normal. No se observa derrame pericárdico. Sonda nasoenteral. Traqueostomía con extremo distal a 2.8 cms de la carina.
Impresión: Examen negativo para tromboembolismo pulmonar. Condensación y atelectasias basales en lóbulos inferiores, lóbulo medio y del segmento lingular del LSI.